Informe de TC de tórax
Descripción de hallazgos: Vía aérea central permeable. Nódulo pulmonar sólido pericisural, de morfología triangular de 6 mm, en el segmento posterior de lóbulo superior derecho (Imagen 186), con aspecto de linfonodo intrapulmonar. No se identifica nódulos sospechosos ni focos de condensación. No se observa derrame pleural. Grandes vasos mediastínicos de calibre y trayecto conservados. Placas calcificadas en región sinusal aórtica y válvula aórtica. Ateromatosis en arco aórtico y aorta descendente. Corazón de tamaño normal. No se identifica derrame pericárdico. No se reconoce de adenopatías mediastínicas. Nódulo tiroideo izquierdo de 5 mm. Esqueleto sin lesiones traumáticas ni infiltrativas.
Impresión: Ateromatosis aórtica. Nódulo tiroideo izquierdo.